TC de tórax
Hallazgos: Masa parahiliar derecha, que compromete los lóbulos superior y medio, de 11 cm en su eje mayor, heterogénea, bien definida, con un componente sólido que realza tras la administración del medio de contraste, y un componente líquido, posiblemente necrótico y pequeñas calcificaciones puntiformes aisladas en su interior. Ocluye la rama bronquial para el segmento anterior del LSD. Al menos tres nódulos subpleurales en el segmento posterior del lóbulo superior derecho de hasta 1cm en su base. Focos de condensación del segmento anterior, posterior y apical del lóbulo superior derecho, con imágenes de broncograma aereo, asociado a bandas atelectásicas en el parénquima adyacente. Hay septos engrosados, engrosamiento de intersticio peribroncovascular, y atenuación en vidrio esmerilado. Aorta torácica, troncos arteriales supra aorticos y arteria pulmonar de calibre normal y permeables. Corazón de tamaño normal, sin derrame pericardico. Adenopatias mediastínicas mayores a 11mm, con componente necrotico. Leve cantidad de derrame pleural derecho. Hepatomegalia difusa asociada a múltiples imágenes de sustitución hepáticas, con centro hipodenso, de aspecto necrotico.
Impresión: Masa sòlida parahiliar derecha de aspecto neoplàsico, asociado a nódulos subpleurales derechos, y lesiones de aspecto secundario en parénquima hepático. Septos engrosados y atenuación en vidrio esmerilado, podrìa corresponder a compromiso por linfangitis. Focos de condensación y derrame pleural a derecha, considerar proceso inflamatorio.infeccioso agregado.